Informe de TC de tórax

Hallazgos:
Árbol traqueo bronquial principal permeable. No se observa focos de condensación. No se observa nódulos de aspecto sospechoso. Las pequeñas opacidades peribronquiales bibasales de aspecto residual sin cambios. Grandes vasos mediastínicos de trayecto y calibre normales. No se observa linfonodos mediastínicos ni hiliares aumentados de tamaño. Esqueleto torácico sin evidencias de lesión traumática ni destructiva.

Impresión diagnóstica:
Examen sin evidencias de diseminación intratorácica de primario conocido.